TC de tórax

Descripción de hallazgos:
Vía aérea principal permeable. Persiste la extensa panalización macroquística pulmonar bilateral de predominio basal, periférica, asimétrica, mayor a derecha, cambios significativos respecto al último examen, que al igual que las imágenes nodulares endoluminales que se ubica en zonas declives, con semiluna aérea hacia anterior y otras de menor tamaño en el lóbulo inferior izquierdo. Han aparecido múltiples focos de vidrio esmerilado con engrosamiento septal en ambos lóbulos superiores y en el segmento superior de los lóbulos inferiores. No se observa nódulos pulmonares de carácter sospechoso. No se observa derrame pleural. Calcificación gruesa basal bilateral. Leve dilatación del tronco arterial pulmonar, mide 30 mm. Aorta torácica y troncos supraaórticos con extensas calcificaciones parietales. Linfonodos mediastínicos levemente aumentados de tamaño hasta 10 mm, sin cambios. Corazón de tamaño normal. Calcificaciones coronarias, del anillo mitral y de la válvula aórtica. Gran hernia hiatal con ascenso de fondo parte del cuerpo gástrico al tórax. No se observa lesiones óseas agresivas. Fractura y esclerosis del cuerpo vertebral T8 y acuñamiento cuerpo vertebrales dorsales inferiores.

Impresión:
Enfermedad pulmonar difusa fibrosa compatible con UIP, estable, con imégenes compatibles con micetomas en los lóbulos inferiores, sin cambios respecto a examen de mayo 2019. Focos de vidrio esmerilado bilaterales de aspecto inflamatorio, pueden ser de origen infeccioso o traducir exacerbación. Resto sin cambios.